Descripción de hallazgos:
Árbol traqueo bronquial principal permeable. No se observan condensaciones. Nódulo de 5 mm de diámetro en lóbulo medio, sin cambios (imagen 169). Persisten las opacidades nodulares mal definidas en segmento basal lateral del lóbulo inferior derecho de 6 y 9 mm respectivamente (imagen 248), así como la opacidad nodular periférica en el segmento basal lateral del lóbulo inferior izquierdo de 5 mm (imagen 234), todas sin cambios significativos de tamaño. Nódulo paracisural en el segmento superior del lóbulo inferior izquierdo de similar tamaño (imagen 123), mide 5mm. No han aparecido nuevos nódulos mayores de 5 mm. Fina banda atelectásica en el segmento basal posterior del lóbulo inferior izquierdo, en resolución. No se observa derrame pleural. Corazón de tamaño normal. Pericardio sin alteraciones. Grandes vasos mediastínicos de trayecto y calibre normales. Reservorio de quimioterapia en región pectoral superior derecha, con extremo distal del catéter en vena cava superior. No se observa linfonodos mediastínicos aumentados de tamaño. Esqueleto torácico sin lesiones de aspecto agresivo.

Impresión:
Control de nódulos pulmonares, estables, sin cambios significativos de tamaño. Banda atelectásica en lóbulo izquierdo.